Informe de TC de tórax
Descripción de hallazgos: Árbol tráqueo-bronquial principal permeable. Grandes vasos mediastínicos de trayecto y calibre normal. Calcificaciones parietales aorta toráxica. Pulmones bien insuflados, sin sombras de condensación. Bandas densas en ambos vértices e imagen lineal densa en segmento posterior de lóbulo superior derecho de aspecto residual. Focos de bronquiectasias y bronquiolectasias en ambos lóbulos inferiores, lóbulo medio y língula, con predominio en segmentos basales posteriores, asociado a engrosamiento septal y algunas imágenes de árbol en brote que indican impactación mucosa de la vía aérea periférica. Nódulo paracisural de 4mm en segmento lingular No se observa derrame pleural. Linfonodos mediastínicos discretamente aumentados de tamaño, algunos calcificados. Corazón de tamaño normal.
Impresión diagnóstica: Bronquiectasias y bronquiolectasias bilaterales de predominio de lóbulos inferiores Nódulo pulmonar lingular de aspecto benigno.